Tomografía computada de tórax
Hallazgos: Árbol traqueo-bronquial principal permeable, con cánula endotraqueal a 52 mm de la carina. Se ha resuelto completamente el neumotórax derecho. Múltiples condensaciones pulmonares bilaterales en todos los lóbulos, de distribución peribroncovascular y periférica, con predominio peribroncovascular, se acompañan de dilatación bronquial, especialmente en el pulmón derecho. Las condensaciones del segmento lingular inferior y del lóbulo inferior izquierdo han disminuido discretamente de tamaño, el resto de las condensaciones permanece en similar. Líquido pleural laminar bilateral. Catéter venoso de inserción periférica izquierda con extremo distal en vena subclavia izquierda y catéter venoso central izquierdo con extremo distal insinuado en vena cava superior. Tubo de drenaje derecho fuera de la cavidad pleural, con extremo distal en el tejido adiposo subcutáneo profundo de de la pared anterolateral derecha inferior, con escaso enfisema asociado del trayecto. Sonda en tubo digestivo con extremo distal en estómago. Resto del estudio sin nuevos hallazgos relevantes que consignar.
Impresión diagnóstica: Resolución del neumotórax derecho. Tubo de drenaje derecho en pared torácica. Neumonía multifocal, sin variaciones significativas y con algunos signos de organización.